TC de tórax

Hallazgos:
Tráquea y bronquios fuentes permeables. Engrosamiento bilateral marcado de las paredes bronquiales, especialmente en el lóbulo inferior izquierdo y algunos fenómenos de impactación mucosa en dicho lóbulo. Moderado enfisema paraseptal bilateral, mayor en los lóbulos superiores. Algunos nódulos pulmonares bilaterales, de hasta 4 mm. Opacidades de relleno alveolar periféricas en el lóbulo inferior izquierdo y signos de disminución de volumen. Atelectasias subsegmentarias basales derechas. Tenues opacidades en vidrio esmerilado peribroncovasculares en la língula, inespecíficas. Neumotórax izquierdo leve. Tubo de drenaje izquierdo con su extremo en la región póstero-superior del espacio pleural. No se observa derrame pleural. Grandes vasos mediastínicos de calibre y trayecto conservados, con algunas placas de ateroma parietales aórticas. Corazón de tamaño conservado. Algunas burbujas de gas en el mediastino, a nivel paracardìaco izquierdo. Linfonodos mediastínicos de tamaño normal.

Impresión diagnóstica:
Leve neumotórax izquierdo drenado. Opacidades de relleno alveolar y atelectasia parcial del lóbulo inferior izquierdo. Pequeños nódulos pulmonares de naturaleza indeterminada. Algunos signos inflamatorios bronquiales. Mínimo neumomediastino. Ateromatosis aórtica.